Hallazgos:
Árbol tráqueo-bronquial principal permeable. Se ha retirado el tubo endotraqueal. Pulmones hipoinsuflados. Ha aparecido un foco de condensación en el segmento basal posterior y lateral del lóbulo inferior izquierdo y han aumentado los focos de condensación lobulillares del lóbulo superior derecho- Han desaparecido los focos de relleno alveolar presentes en el lobulo medio y lóbulo inferior derecho y lóbulo superior izquierdo en examen previo. El derrame pleural prácticamente ha desaparecido a derecha. A izquierda persiste un lóbulo de derrame pleural en el seno costofrénico posterior. Las hojas pleurales se observan engrosadas a ese nivel. Neumotórax izquierdo laminar. El drenaje pleural izquierdo no guarda relación con el derrame ni con el neumotórax y su extremo distal se encuentra rodeado por el cojinete adiposo epipericárdico. Grandes vasos mediastínicos de trayecto y calibre normal. Placas ateromatosas calcificadas en las paredes aorticas. Linea venosa en vena cava superior. Corazón de tamaño normal.

Impresión diagnóstica:
Desaparición de focos de condensación previos y aparición de nuevos, posiblemente por reinfección. Derrame pleural izquierdo residual en el seno costofrénico posterior, no drenado por el drenaje pleural instalado.